Tomografía computada de tórax

Hallazgos:
Examen con opacificación límite de la arteria pulmonar y sus ramas, en éstas condiciones se identifica aparición de defectos de llenado y dilatación en las ramas para los segmentos apical y posterior del LSD y en la rama para el segmento basal posterior del LID. Persiste el defecto de llene en la rama para el segmento inferior de la língula. El tronco de la arteria pulmonar mide 26 mm de diámetro. Corazón de tamaño normal. Ateromatosis coronaria. Arteria subclavia derecha aberrante y origen común de ambas arterias carótidas comunes, conocidos. El resto de los grandes vasos mediastínicos de trayecto y calibre normal. Leve ateromatosis cálcica aórtica y de troncos supraaórticos. Catéter venoso yugular izquierdo con extremo distal en vena braquiocefálica izquierda. Adenopatías hiliares derechas de hasta 13 mm. El resto de los linfonodos mediastínicos son menores a 10 mm. Derrame pleural bilateral leve y leve derrame pericárdico, no presentes previamente. Tubo pleural con extremo distal en el espacio pleural anterior de la língula. Árbol traqueo-bronquial principal permeable. Tubo traqueal en posición baja, con extremo distal a 19 mm de la carina, apoyado en la pared lateral derecha de la tráquea distal. Persiste de similar extensión el vidrio esmerilado difuso de distribución predominantemente periférica y se han agregado focos de condensación peribroncovasculares y periféricos, mayores en las bases. Enfisema pulmonar sin cambios. Esqueleto torácico sin lesiones de aspecto agresivo. Dilatación de la vía biliar intra y extrahepática de hasta 13 mm y lesión hipodensa hepática izquierda, sin cambios. Sonda enteral con extremo distal a nivel infradiafragmático.

Impresión:
Nuevo tromboembolismo pulmonar segmentario derecho, sin signos de sobrecarga ventricular derecha. Derrame pleural bilateral y derrame pericárdico leves, no presentes previamente. Neumonía multifocal bilateral, de similar extensión, con aumento de los focos de condensación. El resto del estudio sin variaciones significativas.